TC de tórax

Hallazgos:
Vía aérea principal permeable. No se observa imágenes de condensación. Atelectasias subsegmentarias de los lóbulos inferiores. Nódulos pulmonares bilaterales, el mayor de 5 mm en el segmento anterior del lóbulo superior derecho. No se observa neumotórax. Derrame pleural laminar bilateral. Grandes vasos mediastínicos de trayecto y calibre conservados, con extensas placas de ateromas parietales aórticas calcificadas. Corazón levemente aumentado de tamaño, a expensas principalmente de la aurícula izquierda. Calcificaciones en arterias coronarias. Moderado derrame pericárdico. Masa sólida mediastínica prevascular de 32 x 13 mm, que impresiona corresponder a conglomerados de adenopatías. En la región subcarinal se observa otra imagen similar de menor tamaño. Múltiples lesiones osteoblásticas en el esqueleto torácico, destacando una gran lesión esclerótica en tercer arco costal anterior izquierdo, asociada a masa de partes blandas que se extiende a los planos musculares adyacentes, mide aproximadamente 9.2 x 4.7 cm, de mayor tamaño que en examen previo. Pequeña hernia diafragmática posterior izquierda con contenido adiposo.

Impresión diagnóstica:
Pequeños nódulos pulmonares bilaterales compatibles con implantes secundarios. Moderado derrame pericárdico y derrame pleural bilateral laminar. Múltiples lesiones escleróticas del esqueleto torácico compatibles con implantes secundarios, con lesión mayor costal izquierda asociada a masa de partes blandas, de mayor tamaño que en examen previo. Ateromatosis cálcica aórtica de arterias coronarias. Adenopatías mediastínicas. Cardiomegalia leve.